Informe de TC de tórax

Descripción de hallazgos:
Árbol tráqueo-bronquial principal permeable. No observo signos de condensación. Pequeño nódulo de 3 mm en relación a la cisura mayor del pulmón izquierdo (imagen 61). Superficies pleurales y pericardio sin alteraciones. Grandes vasos mediastínicos de calibre y trayecto normal. No se observan linfonodos mediastínicos aumentados de tamaño. Leve ateromatosis de la aorta. Aplastamiento de cuerpo vertebral de T12, sin imagen de partes blandas asociado. Linfonodos axilares levemente aumentados de tamaño de hasta 10 mm.

Impresión:
Linfonodos axilares levemente aumentados de tamaño. Fractura por aplastamiento de T12